HALLAZGOS: Aorta torácica de calibre y trayecto conservados en todos sus segmentos. La aorta ascendente mide 30 mm y la descendente 24 mm. Arterias bronquiales visibles, de calibre normal. Tronco de la arteria pulmonar de 24 mm de diámetro. Corazón de tamaño normal. Ateromatosis calcificada de arterias coronarias. Linfonodos mediastínicos de tamaño normal. Superficies pleurales con engrosamiento apical. Pericardio sin alteraciones. No se observa derrame. Árbol traqueo-bronquial principal permeable, con secreciones en tráquea y bronquio fuente derecho. Foco de condensación en segmento medial del LM, asociado a vidrio esmerilado, y bronquiolectasias. Dos calcificaciones en el espesor de la condensación. No se observan nódulos de aspecto sospechoso. Cambios degenerativos en columna dorsal. Nódulo suprarrenal izquierdo de 14 mm y -20 UH.
IMPRESIÓN: Foco de condensación asociado a vidrio esmerilado y bronquiolectasias en lóbulo medio. Ateromatosis coronaria. Nódulo suprarrenal izquierdo compatible con mielolipoma.